TC de tórax
Descripción de hallazgos: Importante aumento de tamaño de la glándula tiroides, que se extiende al mediastino superior y determina estenosis significativa de la tráquea. La venas yugulares internas están rechazadas a lateral y su lumen se observa prácticamente obliterado a nivel del estrecho torácico superior. El tejido glandular muestra densidad heterogénea y aspecto multinodular, con un nódulo dominante a derecha de 49 mm y a izquierda de 32 mm. Presenta además algunas calcificaciones en su espesor. No se observan imágenes de condensación ni nódulos sospechosos. Superficies pleurales y pericardio sin alteraciones. Corazón de tamaño normal. Grandes vasos mediastínicos de trayecto y calibre normales. No se observan linfonodos mediastínicos aumentados de tamaño. Esqueleto torácico sin lesiones traumáticas ni infiltrativas evidentes.
Impresión diagnóstica: Bocio difuso multinodular con extensión mediastínica.